TOMOGRAFÍA COMPUTADA DE TÓRAX
HALLAZGOS: Contraste adecuado de la arteria pulmonar y sus ramas, no se observaron defectos de llenado en el árbol arterial pulmonar que sugieran trombos. El tronco de la arteria pulmonar mide de 27 mm. Corazón de tamaño normal, calcificaciones en arterias coronarias. No se observa derrame pericárdico ni derrame pleural. Muy pequeña hernia hiatal por deslizamiento. Leve aumento de tamaño difuso de la glándula tiroides. No se identificaron adenopatías. Aorta de calibre normal, tortuosa, con algunas calcificaciones parietales. Vía aérea principal permeable. Focos de vidrio esmerilado pequeños parcheados de predominio periférico bilaterales en todos los lóbulos, no se observa condensaciones. Algunas bandas parenquimatosas periféricas en los lóbulos inferiores. Sin lesiones óseas de carácter agresivo.
IMPRESIÓN DIAGNÓSTICA: Sin evidencias de tromboembolismo pulmonar. Neumonía multifocal con patrón altamente sugerente de Covid 19. Ateromatosis aortocoronaria. Pequeña hernia hiatal. Bocio leve.